HALLAZGOS:
Tráquea y bronquios permeables. No se observan nódulos pulmonares. No se observan focos de condensación. Superficies pleurales normales. Grandes vasos de configuración y calibre conservado. Corazón de tamaño normal. No se observan linfonodos hiliares o mediastínicos aumentados de tamaño. Linfonodos paracardíacos levemente prominentes.

IMPRESIÓN DIAGNÓSTICA:
Examen sin hallazgos sugerentes de diseminación secundaria intra torácica.